TOMOGRAFÍA COMPUTADA DE TÓRAX
HALLAZGOS: El árbol traqueo bronquial principal se observa permeable. Pequeños nódulos pulmonares bilaterales, no mayores de 3 a 4 mm de diámetro. También se observa varios nódulos pleurales, algunos de ellos, en planos cisurales, no mayores de 5 a 6 mm de diámetro. Acùmulo de secreciones en la pared posterior de la traquea distal. No se observan linfonodos mediastínicos aumentados de tamaño. Placas calcificadas en las paredes aórticas. Elongación del tronco arterial braquiocefálico derecho. Numerosas lesiones nodulares escleróticas en cuerpos vertebrales y algunos arcos costales. Cámaras cardíacas de tamaño normal.
IMPRESIÓN DIAGNÓSTICA: Imágenes nodulares pulmonares y pleurales posiblemente metástasis. Lesiones focales escleróticas en cuerpos vertebrales y arcos costales compatible con metástasis.